TC de tórax

Descripción de hallazgos:
Examen técnicamente limitado por artefacto de movimiento del paciente. Pulmones hipoinsuflados, sin imagen de condensación, con significativa menor cantidad de opacidades de relleno alveolar, que han evolucionado a opacidades tenues en vidrio esmerilado. Ha aumentado el derrame pleural izquierdo, produciendo atelectasia pasiva parcial el lóbulo inferior izquierdo y del segmento lingular inferior. Derrame pericárdico moderado, de mayor magnitud que en el examen previo. El resto del estudio no presenta cambios significativos que consignar.

Impresión:
Disminución del compromiso parenquimatoso al comparar con estudio previo. Leve derrame pleural izquierdo, con atelectasia pasiva parcial del lóbulo inferior ipsilateral y del segmento lingular inferior. Moderado derrame pericárdico. Cardiomegalia de predominio auricular.